TC de tórax
Descripción de hallazgos: Insuficiencia cardíaca, cardiopatía estudio, sospecha de isquemia versus TEP crónico. Hallazgos. Adecuado contraste de la arteria pulmonar y sus ramas, no se observa defectos de llenado de tipo agudo ni crónico que sugieran trombos. Tronco arterial pulmonar mide 29 mm, de calibre conservado. Corazón globalmente aumentado de tamaño, con adecuada relación entre sus cámaras. Calcificaciones en el anillo valvular mitral y en los velos de la válvula aórtica. No se observa derrame pericárdico. Aorta torácica de calibre conservado, con calcificaciones parietales. No se observaron adenopatías según criterio de tamaño, tampoco derrame pleural. Vía aérea principal permeable. Enfisema pulmonar paraseptal leve. Retículo y vidrio esmerilado pulmonar periférico asociado algunas bronquiolectasias por tracción, con un foco de panalización en el lóbulo inferior derecho. Secuelas de fracturas costales anteriores bilaterales. No se observa lesiones óseas de carácter agresivo.
Impresión: Sin evidencias de tromboembolismo pulmonar. Cardiomegalia. Enfermedad pulmonar difusa con fibrosis, con patrón de neumonía intersticial usual (UIP). Ateromatosis aórtica.